Hallazgos: Masa de 8 x 7 x 5 cm aproximadamente en el lobulo superior izquierdo, con realce heterogéneo tras la administración de contraste, que impronta el bronquio principal izquierdo y sus ramas y rodea el bronquio fuente hasta 3 cm. de la carina. La masa descrita obstruye completamente la arteria pulmonar principal izquierda, y ocluye la vena pulmonar superior. Traquea y bronquios derechos permeables. Derrame pleural izquierdo moderado, con realce de las hojas pleurales. Adenopatía preaórtica de 2,5 cm., con centro hipodenso. Corazón de tamaño normal. En el campo pulmonar derecho hay 3 nódulos no calcificados de entre 3 y 5 mm.
Impresión: Masa pulmonar central en el ampo pulmonar izquierdo asociado a adenopatiaza mediastinicas, derrame pleural y nódulos en el campo pulmonar derecho.